Tomografía computada de tórax
Hallazgos: Árbol tráqueo-bronquial principal permeable. Grandes vasos mediastínicos de trayecto y calibre normal. Pulmones bien insuflados, no se observan imágenes de condensación. Múltiples nódulos pulmonares, los mayores de 13 mm en segmento superior LID y de 12 mm en segmento anteromedial de LII, sin cambios respecto a examen previo. Derrame pleural derecho de leve cuantía que ha aumentado respecto a control previo. Leve derrame pleural izquierdo. No se observa linfonodos mediastínicos aumentados de tamaño. Corazón de tamaño normal. Cambios degenerativos de la columna vertebral dorsal.
Impresión: Múltiples lesiones pulmonares de aspecto metastásico, sin cambios. Derrame pleural leve bilateral.